TC de tórax
Hallazgos: Árbol tráqueo-bronquial principal permeable. Grandes vasos mediastínicos de trayecto y calibre normal. Calcificaciones en arco aórtico. Pulmones bien insuflados, sin sombras de condensación. Nódulo de 6 mm en el segmento lateral del lóbulo medio derecho, adyacente al plano de la cisura mayor. Nódulo periférico en vidrio esmerilado, en el segmento apico-posterior del lóbulo superior izquierdo de 9 mm. Nódulo de 3 mm en el segmento anterior del lobulo superior izquierdo. No se observa derrame pleural. Linfonodos paracardiacos aumentados de tamaño de 15 y 13 mm de diámetro. Corazón de tamaño normal. En cortes abdominales altos, se identifica signos sugerentes de daño hepático crónico, con numerosas lesiones nodulares hipercaptantes. Abundante circulación portal colateral. Esplenomegalia. Ascitis.
Impresión diagnóstica: Nódulos pulmonares de naturaleza indeterminada. Signos sugerentes de Hepatocarcinoma multifocal.